HALLAZGOS: Árbol traqueo-bronquial principal permeable. Pulmones sin imágenes de condensación ni nódulos mayores a 4 mm. Tenues opacidades parcheadas en vidrio esmerilado en el lóbulo inferior izquierdo, de distribución peribroncovascular. Superficies pleurales sin alteraciones. Corazón levemente aumentado de tamaño. Pericardio sin derrame. Extensas calcificaciones del plano valvular aórtico y en arterias coronarias. Grandes vasos mediastínicos de trayecto y calibre normales. Placas de ateroma calcificadas marginales en raíz aórtica y en arco aórtico medio-distal. No se observa calcificaciones en la aorta ascendente tubular. Linfonodos mediastínicos prominentes, de ubicación paratraqueal bilateral superior e inferior, paraórtico y subaórtico, e hiliares bilaterales, todos menores a 10 mm en su eje menor. Esqueleto torácico sin lesiones traumáticas ni infiltrativas evidentes.
IMPRESIÓN: Signos de valvulopatía aórtica. Ateromatosis aorto-coronaria. Tenues opacidades en vidrio esmerilado en el lóbulo inferior izquierdo, de probable origen inflamatorio.